HALLAZGOS:
Aorta torácica de calibre normal en todos sus segmentos evaluables, sin hematomas parietales ni flap de disección. Orígenes de los troncos supraaórticos permeables y de calibre normal. Tronco de la arteria pulmonar de calibre normal, mide 22 mm de diámetro. Corazón de tamaño normal. Linfonodos mediastínicos de tamaño normal. Superficies pleurales y pericardio sin alteraciones. Árbol traqueo-bronquial principal permeable. No se observa imágenes de condensación ni nódulos sospechosos. Esqueleto torácico sin lesiones destructivas ni infiltrativas.

IMPRESIÓN:
Examen sin hallazgos patológicos.